INFORME DE TC DE TÓRAX
HALLAZGOS: Árbol tráqueo bronquial principal permeable. Pulmones adecuadamente insuflados, no se identifican imágenes de condensación ni sospechosos. Pequeños nódulos calcificados de 2 mm. en el lóbulo superior derecho sin cambios. Superficies pleurales y pericardio sin alteraciones. Corazón de tamaño normal. A nivel de la vena cava superior. Grandes vasos mediastínicos de trayecto y calibre normal. No se identifican nódulos aumentados de tamaño. Lóbulo tiroídeo izquierdo, sin cambios. No se observa lesiones óseas traumáticas ni destructivas.
IMPRESIÓN DIAGNÓSTICA: Examen sin hallazgos sugerentes de diseminación de su enfermedad en el tórax